Informe de TC de tórax
Hallazgos: Tráquea y bronquios principales permeables. Enfermedad pulmonar difusa caracterizada por retículo intralobulillar, engrosamiento interlobulillar, asociado a algunas opacidades en vidrio esmerilado y bronquiolectasias por tracción. No se observa panal. Dichos hallazgos se distribuyen de manera periférica y son mayores a derecha. Patrón en mosaico asociado, con áreas de atrapamiento aéreo. Nódulos pulmonares adosados a las cisuras bilaterales, el mayor es sólido de 9mm (Imagen128), otro solido de 5mm (Imagen 123) ambos en segmento superior del LII y de 4 mm en lóbulo medio (Imagen 119). Nódulo perivascular de 4mm en segmento ápico posterior del LSI (Imagen 115). Superficie pleural y pericárdica sin alteraciones. Grandes vasos mediastínicos de grosor y calibre normales. Corazón de tamaño normal. Adenopatía subcarinal de hasta 10mm en su eje menor. Estructura ósea sin lesiones infiltrativas ni traumáticas. Cambios degenerativos en columna dorsal.
Impresión diagnóstica: Enfermedad pulmonar difusa con fibrosis, de patrón no consistente con UIP, en el contexto sugerente de compromiso pulmonar secundario a artritis reumatoide. Extenso atrapamiento aéreo, consistente con compromiso de la vía aérea en este mismo contexto. Nódulos pulmonares bilaterales, con características de posibles linfonodos. Adenopatía subcarinal derecha.